Informe de TC de tórax

Hallazgos:
Árbol traqueo-bronquial principal permeable. No se observan imágenes de condensación ni nódulos. Superficies pleurales y pericardio sin alteraciones. Corazón de tamaño normal. Grandes vasos mediastínicos de trayecto y calibre normales. Ateromatosis cálcica de la aorta descendente. No se observan linfonodos mediastínicos aumentados de tamaño. Fractura no desplazada del 7° arco costal anterior derecho y del 8° arco costal anterior ipsilateral, ésta última presenta distracción de hasta 9 mm y cabalgamiento entre sus segmentos. Fractura no desplazada del 9,10 y 11° arco costal posterior derecho. Columna dorsal sin lesiones traumáticas ni infiltrativas evidentes.

Impresión diagnóstica:
Fracturas costales derechas. Ateromatosis aórtica.